TC DE TÓRAX

HALLAZGOS:
Vía aérea principal permeable. No se observan imágenes de condensación. Pequeño nódulo subpleural de 5 mm (imagen 226) en el segmento basal lateral del lóbulo inferior izquierdo. Corazón de tamaño normal. Superficie pleural y pericárdica sin alteraciones. Grandes vasos mediastínicos son de calibre y trayecto conservados No se observan adenopatías mediastínicas. Esqueleto torácico sin lesiones de aspecto infiltrativo ni destructivas.

IMPRESIÓN:
Pequeño nódulo subpleural izquierdo, inespecífico.